TC de tórax

Descripción de hallazgos:
Árbol tráqueo-bronquial principal permeable. Leve engrosamiento de las paredes bronquiales. Nódulo subpleural mediastínico de 9 mm en segmento apical del lóbulo superior derecho. Nódulo de 7 mm en segmento superior del lóbulo inferior derecho. Nódulo de 4 mm en segmento ápico posterior del lóbulo superior izquierdo. Nódulos de 4 mm y de 10 mm en segmento basal lateral del lóbulo inferior izquierdo. Nódulo subpleural de 6 mm en segmento basal posterior del lóbulo inferior izquierdo. Fenómenos atelectásicos basales derechos y en lóbulo medio. Derrame pleural laminar bilateral. Linfonodos subaórticos, subcarinales, paracardiacos derechos e hiliares derechos parcialmente calcificados, menores de 10 mm. Grandes vasos mediastínicos de trayecto y calibre normal. Placas ateromatosas aorticas y calcificadas. Corazón de tamaño normal. Calcificaciones en arterias coronarias. Masa heterogénea hepática que infiltra la vena cava superior y se extiende al lumen de la aurícula derecha.

Impresión diagnóstica:
Signos de trombosis tumoral de vena cava inferior con extensión a aurícula derecha. Derrame pleural laminar bilateral. Nódulos pulmonares bilaterales de naturaleza indeterminada. Ateromatosis aortocoronaria.